TC de tórax
Hallazgos: Extensa masa pulmonar paramediastínica en el lóbulo superior derecho, de contornos irregulares, con algunas calcificaciones en su espesor y que muestra realce heterogéneo con el uso de contraste. La lesión descrita mide aproximadamente 95 x 57 x 73 mm en sus diámetros anteroposterior, transverso y cefalocaudal respectivamente, asocia engrosamiento septal, vidrio esmerilado y retracción del parénquima adyacente, engloba la rama de la arteria pulmonar para el LSD e invade el mediastino anterior contactando la tráquea, sin identificar un plano de clivaje. Asocia adenopatías paratraqueales superiores e inferiores bilaterales, prevasculres, subaórticas, subcarinales e hiliares ipsilaterales. Nódulo pulmonar subpleural en LSD de 10 mm, con el aspecto de lesión satélite. Árbol traqueo-bronquial principal permeable, con tubo traqueal a 34 mm de la carina. Engrosamiento bronquial difuso, mayor en lóbulos superiores. Enfisema pulmonar paraseptal y centrolobulillar moderado, mayor en lóbulos superiores. Bandas ateletásicas bibasales. Derrame en pleural laminar derecho. Pericardio sin alteraciones. Corazón de tamaño normal. Dilatación y contenido hipodenso del segmento supracarinal de la vena ácigos, compatible con trombo. No hay representación de su cayado. Ateromatosis calcificada en arco y porción descendente de la aorta, arteria subclavia y troncobraquiocefálico derechos. Esqueleto torácico sin lesiones de aspecto agresivo. Línea venosa yugular derecha con extremo distal en vena cava superior, presenta una imagen hipodensa sugerente de trombo a nivel de la confluencia yugulosubclavia.
Impresión: Masa pulmonar del LSD de aspecto neoplásico con signos de invasión a mediastino, asociada a adenopatías hiliares y mediastínicas bilaterales. Moderado enfisema pulmonar. Ateromatosis aórtica y de vasos supra-aórticos. Trombosis de venas ácigos y yugular interna izquierda. Derrame pleural laminar izquierdo.